Informe de TC de tórax
Hallazgos: Arteria pulmonar y ramas principales permeables, sin evidencias de trombos. El tronco de arteria pulmonar mide 20 mm. Corazón de tamaño conservado, con una relación ventrículo derecho-ventrículo izquierdo menor de uno. No se observan trombos intracavitarios. Aorta torácica permeable y de calibre conservado. Linfonodos mediastínicos de tamaño normal. Linfonodos hiliares bilaterales de hasta 9 mm. Vía aérea principal permeable. No se observan imágenes de condensación. Nodulo subpleural adosado en LII parcialmente calcificado. Fenómenos atelectásicos en los lóbulos inferiores. No se observa derrame pleural ni neumotórax.
Impresión diagnóstica: Angiotac de tórax sin hallazgos de significado patológico.